INFORME DE TC DE TÓRAX

HALLAZGOS:
Examen técnicamente adecuado, con buena opacificación de la arteria pulmonar y sus ramas. No se observan defectos de llene en el árbol arterial pulmonar compatibles con trombos. Tronco de la arteria pulmonar de 23 mm de diámetro. Cámaras cardiacas de tamaño conservado, con relación VD/VI < 1. Grandes vasos mediastínicos sin alteraciones. Ateromatosis cálcica aorto coronaria. No se observan linfonodos mediastínicos aumentados de tamaño. Superficies pleurales y pericardio sin alteraciones. Árbol traqueo-bronquial principal permeable. Engrosamiento bronquial bilateral de predominio central. No se observan focos de condensación ni nódulos sospechosos. Tenue enfisema pulmonar centrolobulillar. Aumento atenuación en vidrio esmerilado periférico bilateral, asociado a retículo intralobulillar mayor en la regiones inferiores. Tenue enfisema centrolobulillar en lóbulos superiores. Esqueleto torácico sin lesiones traumáticas ni infiltrativas evidentes. Colelitiasis.

IMPRESIÓN:
Examen sin evidencias de tromboembolismo pulmonar. Signos de enfermedad pulmonar intersticial con patrón radiológico indeterminado. Tenue enfisema en lóbulos superiores.